Informe de TC de tórax
Hallazgos: Traquea y bronquios principales permeables, de calibre normal. Opacidad en banda, asociada a bronquiectasias por tracción de ubicación paravertebral derecha, adyacente a osteofitos y fenómenos degenerativos vertebrales, compatible con fibrosis posicional. Banda parenquimatosa de aspecto cicatricial en el segmento inferior de la língula. Mínimo enfisema pulmonar paraseptal en lóbulos superiores. Nódulos subpleural de 4 mm en segmento basal lateral del lóbulo inferior izquierdo (imagen 94). Calcificación parietal de la aorta torácica y en las arterias coronarias. Corazón de tamaño normal. No observo derrame pleural ni pericárdico. La glándula suprarrenal izquierda exhibe un nódulo con densidad espontánea de -20 UH, el cual mide 12 mm.
Impresión: No observo evidencia de enfermedad pulmonar difusa, hay foco de fibrosis posicional paramediastínico en lóbulo inferior derecho. Mínimo enfisema. Nódulo pulmonar indeterminado en lóbulo inferior izquierdo. Ateromatosis aorto-coronaria. Adenoma suprarrenal izquierdo.